INFORME DE TC DE TÓRAX

DESCRIPCIÓN DE HALLAZGOS:
Nódulo de 3 mm en el segmento apical del lóbulo superior derecho. Dos nódulos de 2 mm en el segmento ápico-posterior del lóbulo superior izquierdo. Nódulo de 4 mm de diámetro en el segmento lingular inferior. No se observa derrame pleural. El árbol traqueobronquial principal se observa permeable. Abundantes placas calcificadas en las paredes aórticas. No se observa linfonodos mediastínicos aumentados de tamaño. Cámaras cardiacas de tamaño normal. Calcificaciones en arterias coronarias.

IMPRESIÓN DIAGNÓSTICA:
Ateromatosis cálcica aórtica y coronaria. Pequeños nódulos pulmonares de naturaleza indeterminada en los segmentos mencionados.